Informe de TC de tórax
Hallazgos: Persiste flap de disección que se comienza distal a la emergencia de la arteria sublcavia izquierda, con extensión infradiafragmática. El componente intratorácico presenta trombosis del lumen falso, con disposición en semiluna. Las medidas de la raíz aórtica son: Plano valvular mide 23 mm Región sinusal mide 38 mm Unión sinotubular de 35 mm. Aorta ascendente mide 40 mm Segmento proximal a emergencia de tronco braquiocefálico mide 38 mm. Arco aórtico de 34 mm. La aorta descendente a nivel de la vena pulmonar inferior izquierda presenta un diámetro total de 41 mm, con un lumen falso 11 mm, de leve mayor tamaño con respecto a examen previo. Se observa pseudoaneurisma de arteria intercostal derecha en aorta descendente torácica distal. El lumen verdadero se observa permeable y a nivel de la confluencia de las venas hepáticas persiste reentrada de flujo al lumen falso. El tronco de la arteria pulmonar mide 22 mm. Corazón de tamaño normal, con adecuada relación ventrículo derecho-ventrículo izquierdo (menor a 1). Pericardio fino sin derrame. No se observan linfonodos mediastínicos aumentados de tamaño. Árbol tráqueo-bronquial principal permeable. No se observan focos de condensación ni nódulos pulmonares sospechosos. No se observa derrame pleural ni neumotórax. Pleura fina. Algunas áreas de enfisema a nivel del lóbulo medio y lóbulo inferior bilateral.
Impresión: Control de disección aórtica Stanford B con dilatación de la aorta descendente y trombosis del lumen falso. Leve dilatación de la aorta ascendente.